TC DE TÓRAX
DESCRIPCIÓN DE HALLAZGOS: Árbol tráqueo bronquial principal permeables, con algunas secreciones endoluminales. Se observa traqueostomía. Sonda enteral con extremo distal en estómago. Se observa una vía venosa subclavia izquierda con extremo distal en aurícula derecha. Ha disminuido el derrame pleural bilateral en comparación a examen previo del 27 de abril, asociado a condensaciones bibasales mayor a derecha con broncograma aéreo. Atelectasia del lóbulo medio derecho. No observo nódulos pulmonares. No se observa neumotórax. No se observan linfonodos mediastínicos aumentados de tamaño. Corazón de tamaño normal. En relación al cojinete adiposo epipericardico derecho se observa una imagen ovalada de apariencia quistica, de aproximadamente 4 cm de longitud y 2 cm de diámetro. No se observa derrame pericárdico. Grandes vasos mediastínicos sin alteraciones, aorta con algunas calcificaciones parietales. En el lóbulo tiroideo derecho se observa un nódulo con calcificaciones en su interior de 13 mm de diámetro mayor.
IMPRESIÓN DIAGNÓSTICA: Leve a moderado derrame pleural bilateral mayor a izquierda, asociado a condensaciones bibasales. Foco de condensación del lóbulo inferior derecho. Atelectasia del lóbulo medio. No se observa neumotórax. Nódulo tiroideo derecho parcialmente calcificado de estimarse necesario sugiere estudio con ecografía.